INFORME DE TC DE TÓRAX
HALLAZGOS: Estudio limitado por adquisición en espiración y artefacto de movimiento respiratorio. Vía aérea central permeable, con leve disminución de calibre de los bronquios fuentes. Leve ascenso del hemidiafragma izquierdo. Enfisema centrolobulillar y paraseptal bilateral. Opacidades reticulares pulmonares bilaterales de predominio bibasal, asociadas a bronquiolectasias por tracción. No se observa panalización como rasgo predominante. Opacidad pulmonar focal y subpleural en segmento basal anteromedial del lóbulo inferior izquierdo. Pequeñas calcificaciones periféricas pulmonares bibasales. Leve derrame pleural bilateral. No se observa neumotórax. Grandes vasos mediastínicos de calibre conservado, con placas de ateroma mixta parietales aórticas. Corazón de tamaño conservado. Finas calcificaciones en plano valvular aórtico. Calcificaciones en arterias coronarias. Algunos linfonodos mediastínicos menores de 10 mm. Catéter yugular derecho con extremo en vena cava superior. Gran hernia hiatal con tejido adiposo, estructuras vasculares, fondo y parte del cuerpo gástrico ascendidos al tórax. Pequeña hernia diafragmática posterior derecha con contenido adiposo.
IMPRESIÓN DIAGNÓSTICA: Enfisema pulmonar asociado a signos de enfermedad pulmonar difusa con fibrosis. Opacidad pulmonar focal en lóbulo inferior izquierdo. Derrame pleural bilateral. Hernia hiatal. Ateromatosis aórtica y coronaria.